TC DE TÓRAX
DESCRIPCIÓN DE HALLAZGOS: Arbol traqueobronquial de calibre normal, permeable. Vaso supra aórtico de configuración habitual. Aorta de calibre conservado, permeable. Arteria pulmonar de calibre normal, se logra adecuada opacificación de sus ramas principales, sin imágenes sugerentes de trombos endoluminales. Se observan algunos linfonodos mediastínicos en el espacio prevascular de hasta 13 mm. y otros precarinales aumentados en número. Aumento de tamaño del corazón asociado a importante derrame pericárdico que se distribuye en forma difusa con una densidad menor a 20 UH aproximadamente y con un tenue realce del pericardio que lo rodea. Campos pulmonares bien insuflados, no identifico imágenes sugerentes de nódulos en este estudio, se observa aumento del diámetro de los elementos vasculares. Imágenes de condensaciones bibasales asociado a leve derrame pleural bilateral mayor a izquierda. Se observa escaso cantidad de derrame en cisuras en forma bilateral.
IMPRESIÓN: Signos de derrame pericárdico de probable origen inflamatorio. Condensación atelectasicas bibasales asociada a derrame pleural bilateral mayor a izquierda. Linfonodos mediastínicos aumentados de tamaño, de aspecto reactivo